Tomografía computada de tórax
Hallazgos: Árbol traqueo-bronquial permeable. Leve patrón en mosaico en el lóbulo inferior izquierdo, inespecífico. Bandas de aspecto cicatricial en los segmentos ápico-posterior del lóbulo superior izquierdo, segmento superior del lóbulo inferior derecho, lateral del lóbulo medio y para-cisural izquierdo en el lóbulo inferior. No se observa imagen de condensación ni nódulos sospechosos. Nódulo sólido de 4 mm en el segmento superior del lóbulo inferior izquierdo, posiblemente endobronquial. Superficie pleural y pericárdico sin alteraciones. Corazón de tamaño normal. Vasos mediastínicos de trayecto y calibre normal. No se observa linfonodos mediastínicos de tamaño mayor de 10 mm. Linfonodo paracardiaco derecho de 4 mm. Esqueleto sin lesiones infiltrativas. Secuelas de fracturas costales posteriores a derecha, posiblemente postquirúrgicas. Dos nódulos en el espesor del tejido mamario izquierdo, mayor de 12 mm.
Impresión: Nódulos mamarios izquierdos. Resto del examen sin hallazgos de significado patológico específico.